Informe de TC de tórax

Hallazgos:
El estudio con ventana ósea demostró una fractura de rasgo lineal poco desplazada con hematoma adyacente, ubicada en el arco anterior tras 6° costilla derecha sin otras lesiones significativas. Tráquea y bronquios principales permeables. Pulmones de volumen normal presentando moderado enfisema y distribución heterogénea centrolobulillar y en lóbulos superiores, asociado a algunas opacidades finas centrolobulillares en vidrio esmerilado. No observo derrame pleural ni derrame pericárdico. No se demostró adenopatías mediastínicas. Aorta torácica con calcificación del arco.

Impresión diagnóstica:
Fractura costal anterior derecha, reciente.